Informe de TC de tórax
Descripción de hallazgos: Árbol traqueo-bronquial principal permeable con secreciones traqueales altas. No se observa imágenes de condensación ni nódulos sospechosos. Superficie pleural y pericardio sin alteraciones. Corazón de tamaño normal. Calcificaciones en arterias coronarias. Grandes vasos mediastínicos de trayecto y calibre conservados. Destaca engrosamiento parietal concéntrico hipodenso del segmento proximal de la arteria subclavia izquierda, del arco aórtico distal, aorta descendente proximal y aorta descendente a nivel de la crura diafragmática, sin alteración del tejido adiposo circundante. No se identifica linfonodos mediastínicos aumentado de tamaño. No se observa lesiones óseas traumáticas ni destructivas.
Impresión diagnóstica: Engrosamiento parietal aórtico y de arteria subclavia izquierda proximal, sin cambios inflamatorios adyacentes, que pudiera corresponder a compromiso ateromatoso o ser manifestación leve de una vasculitis. Ateromatosis coronaria.